TOMOGRAFÍA COMPUTADA DE TÓRAX

ANTECEDENTES:
Neumonía con derrame pleural.

HALLAZGOS:
Vía aérea permeable. Corazón de configuración normal. No se observa derrame pericárdico. Adenopatías paratraqueales bilaterales, prevasculares, ventana aortopulmonar de hasta 11 mm de diámetro menor. Áreas de opacidad en vidrio esmerilado en ambos pulmones con leve engrosamiento del intersticio axial sugerente de edema. Atelectasia en língula y lóbulo inferior izquierdo. Leve derrame pleural izquierdo.

IMPRESIÓN DIAGNÓSTICA:
Adenopatías mediastínicas. Signos de edema pulmonar. Atelectasias en língula y lóbulo inferior izquierdo. Derrame pleural izquierdo.